HALLAZGOS:
Árbol tráqueo-bronquial principal permeable. Grandes vasos mediastínicos de trayecto y calibre normales. Aorta con calcificaciones parietales. Los tres pequeños nodulos pulmonares derechos no han variado de tamaño. Uno de ellos adherido a la superificie pleural, con aspecto de linfonodo intrapulmonar. No se observa derrame pleural. No se observa linfonodos mediastínicos aumentados de tamaño. Corazón de tamaño normal.

IMPRESIÓN DIAGNÓSTICA:
Nódulos pulmonares de naturaleza indeterminada, sin cambios respecto a examen previo.